Informe de TC de tórax
Hallazgos: Árbol traqueo-bronquial principal permeable. No se identifica imágenes de condensación ni nódulos sospechosos. Nódulo calcificado en el lóbulo medio, benigno. Superficies pleurales y pericardio sin alteraciones. Corazón de tamaño normal. Anillo mitral con calcificaciones. Ateromatosis cálcica de las arterias coronarias. Grandes vasos mediastínicos de trayecto y calibre normales. Escasa ateromatosis cálcica en aorta descendente. Como variante anatómica se evidencia arteria carótida común izquierda con origen en el tronco arterial braquiocefálico derecho No se observa linfonodos mediastínicos aumentados de tamaño. Esqueleto torácico sin lesiones traumáticas ni infiltrativas evidentes. Leve disminución de altura anterior de los cuerpos vertebrales C6 y C7. Aumento de tamaño difuso de la glándula tiroides, con múltiples nódulos en su espesor, el mayor a izquierda de 16 mm y con extensión del lóbulo izquierdo al mediastino superior. Quistes hepáticos sin cambios y quiste renal derecho.
Impresión diagnóstica: Bocio nodular intratorácico. Ateromatosis aorto-coronaria.